Tomografía computada de tórax

Descripción de hallazgos:
Tráquea y bronquio izquierdo permeables, ocupación completa por material hipodenso del bronquio interlobar derecho. Extensas áreas de consolidación que comprometen segmento posterior de lóbulo superior derecho, y segmentos basales de ambos lóbulos inferiores, de baja densidad (en rango de lípidos). En segmento basal medial del lóbulo inferior izquierdo hay una lesión cavitaria adyacente al plano pleural. Moderado a severo enfisema pulmonar. Corazón y vasos mediastínicos son de calibre y trayecto normal. En este estudio no contrastado no se demostró adenopatías mediastínicas. Cánula de gastrostomía in situ.

Impresión:
Extensa neumonía lipoidea multifocal, con componente cavitario en lóbulo inferior izquierdo. Ocupación por material lipoideo del bronquio interlobar derecho. Moderado enfisema.